Tomografía computada de tórax
Antecedentes clínicos: ¿Neumonía?, hemoptisis. Daño hepático crónico.
Hallazgos: Tráquea y bronquios permeables. Focos de condensación extensos centrales que comprometen gran parte de los lóbulos medio e inferior derecho, rodeados de vidrio esmerilado. También hay algunos focos de vidrio esmerilado peribroncovasculares en el lóbulo superior derecho y un foco de condensación y vidrio esmerilado más pequeño en el segmento basal posterior del lóbulo inferior izquierdo. Derrame pleural bilateral laminar. Dilatación de la aorta ascendente, mide 43 mm. El tronco de la arteria pulmonar de calibre normal. Corazón de tamaño normal. Calcificaciones en la válvula aórtica. No se observa derrame pericárdico. Linfonodos mediastínicos de hasta 10 mm. No se observan lesiones óseas de carácter agresivo. Algunas secuelas de fracturas costales bilaterales. Signos de daño hepático crónico.
Impresión: Condensaciones multifocales, con mayor compromiso del pulmón derecho, pueden ser de origen infeccioso o hemorrágico. Dilatación de aorta ascendente.